Tomografía computada de tórax

Descripción de hallazgos:
Árbol tráqueo-bronquial principal permeable. Grandes vasos mediastínicos de trayecto y calibre normal. Pulmones bien insuflados, sin sombras de condensación. Pequeño nódulo pulmonar de 2 mm de diámetro en segmento lingular inferior Quiste pulmonar de 1,28 cm de diámetro en segmento basal posterior del LID Linfonodo hiliar derecho de 1 cm de diámetro, No se observa derrame pleural. No se observa linfonodos mediastínicos aumentados de tamaño. Corazón de tamaño normal. Columna dorsal sin hallazgos patológicos Sonda enteral con su extremo distal en duodeno.**

Impresión diagnóstica:
Pequeño nódulo pulmonar de caracter indeterminado